TOMOGRAFÍA COMPUTADA DE TÓRAX

HALLAZGOS:
Árbol traqueo-bronquial principal permeable. Opacidades lineales fibrosas en ambos ápices pulmonares, sin cambios. Nódulos pulmonares bilaterales (imagen 62, 108, 183, 186, 223, 155, 77), sin cambios respecto a estudio previo. No se observan focos de condensación. Enfisema paraseptal y centrolobulillar con algunas áreas de engrosamiento del intersticio subpleural sugerente de enfermedad intersticial leve, sin cambios. Superficiales pleurales y pericardio sin alteraciones. Corazón de tamaño normal. Ateromatosis cálcica aórtica. Grandes vasos mediastínicos de trayecto y calibre normal. Placas de ateroma calcificadas aórticas y de vasos supraaórticos. Adenopatía por delante del tronco venoso izquierdo (imagen 37), medía 13 mm y actualmente 6 mm en su eje menor. La adenopatía hiliar izquierda ha aumentado de tamaño actualmente mide 16 mm en su diámetro menor y previamente medía 10 mm (imagen 108), de igual manera han aumentado de tamaño las adenopatías preaórticas hasta 10 mm. Linfonodos supraclaviculares izquierdos de hasta 9 mm, sin cambios respecto a estudio previo. Esqueleto óseo sin lesiones destructivas ni traumáticas.

IMPRESIÓN:
Aumento de tamaño de adenopatías mediastínicas y en el hilio pulmonar izquierdo, otros ganglios han disminuido de tamaño o bien permanecen estables con respecto a la tomografía precedente. Nódulos pulmonares bilaterales sin cambios respecto a estudio previo. Leve enfisema pulmonar, asociado a discreta enfermedad intersticial pulmonar. Ateromatosis cálcica aórtica.